Hallazgos: Examen técnicamente adecuado, con buena opacificación de la arteria pulmonar y sus ramas. Defectos de llene centrales en las ramas arteriales para los segmentos basales posterior y medial del LID, compatibles con trombos agudos. Tronco de la arteria pulmonar de 25 mm de diámetro. Cámaras cardiacas de tamaño conservado, con relación VD/VI < 1. Resto de grandes vasos mediastínicos de calibre y trayecto conservado. Ateromatosis aorto-coronaria. Derrame pleural derecho leve. No se observa derrame pericárdico. La lesión de aspecto neoplásico hiliar derecha descrita en estudios previos, que compromete la arteria pulmonar derecha en su bifurcación, vena pulmonar superior del mismo lado y el bronquio para el lóbulo medio determina mayor componente atelectásico de éste último respecto a examen anterior. Resto del árbol tráqueo-bronquial principal permeable. Engrosamiento peribroncovascular de los bronquios para los segmentos basales del LID. Imagen de relleno alveolar periférica, cavitada, en el segmento basal lateral del lóbulo inferior derecho, sin cambios. Bandas fibróticas apicales bilaterales. Enfisema centrolobulillar y paraseptal bilateral moderado. Múltiples adenopatías supraclaviculares, paratraqueal bajo derecho e hiliares derechos. Lesiones osteolíticas de la apófisis transversa derecha de T1, del cuerpo vertebral T2, de la apófisis transversa izquierda de T9 y cuerpo de T12.
Impresión: Tromboembolismo pulmonar agudo de ramas para segmentos basales del LID, sin signos de sobrecarga derecha. Lesión hiliar derecha de aspecto neoplásico con extensión al lóbulo medio y mediastino que determina mayor componente atelectásico del LM respecto a estudio previo. Resto de estudio sin cambios significativos.